Tomografía computada de tórax
Hallazgos: Árbol traqueo bronquial principal permeable. Bronquiectasias cilindricas en el segmento anterior del lóbulo superior derecho, asociado a bandas parenquimatosas, de aspecto cicatricial. No se observa focos de condensación. Patrón de atenuación en mosaico con áreas de atrapamiento aéreo en los cortes espirativos. Dos pequeños nódulos, uno en segmento apico posterior del lóbulo superior izquierdo de 2 mm (imagen 46) y otro en el lateral del lóbulo medio de 3 mm (imagen 123). Pequeño nódulo cisural en el segmento apical del lóbulo superior izquierdo de 3 mm, poligonal, impresiona linfonodo pulmonar (imagen 128). No se observa derrame pleural ni neumotórax. Corazón de tamaño normal. No se observa derrame pericárdico. Grandes vasos mediastínicos de trayecto y calibre conservados. Leve ateromatosis calcificada en el arco aórtico. No se observa linfonodos hiliares ni mediastínicos aumentados de tamaño, . No se observa lesiones óseas traumáticas ni destructivas en el esqueleto torácico. Cambios degenerativos de la columna dorsolumbar. Esteatosis hepática.
Impresión: Bronquiectasias en el lóbulo superior derecho, con áreas de atrapamiento aéreo, que sugieren patología de la vía aérea periférica. Pequeños nódulos pulmonares menores a 3 mm, de aspecto inespecífico. Esteatosis hepática difusa.